Hallazgos:
Vía aérea central permeable. No se identifican focos de condensación ni nódulos sospechosos. Atelectasias subsegmentarias en el segmento medial de lóbulo medio y basal lateral lóbulo inferior derecho. No se reconoce derrame pleural. Corazón de tamaño normal. No se identifica derrame pericárdico. Grandes vasos mediastínicos de calibre y trayecto conservados. No se identifican adenopatías. Esqueleto sin lesiones traumáticas ni infiltrativas. Aumento de volumen y densidad difuso de las partes blandas dorsales izquierdas, de aproximadamente 14 mm de extensión máxima, asociado a discreto aumento de volumen de la musculatura dorsal ipsilateral. No se identifica colecciones. Ha aumentado de tamaño de la glándula tiroides, de aspecto nodular.

Impresión diagnóstica:
Cambios inflamatorios de las partes blandas dorsales izquierda, sin colecciones. Bocio nodular.